Tomografía computada de tórax

Antecedentes:
Enfermedad renal crónica en hemodiálisis. Estenosis venosa central.

Hallazgos:
Vena yugular interna izquierda y subclavia de este mismo lado de trayecto y calibre conservado. El tronco venoso braquiocefálico izquierdo se observa permeable y drena normalmente en la vena cava superior. Signos de trombosis venosa crónica con estenosis significativa de la vena yugular interna derecha y flujo marginal periférico. El flujo cervical derecho drena principalmente por una vena colateral que llega hasta el tronco venoso braquiocefálico de este mismo lado. La vena subclavia derecha de calibre normal y permeable. El tronco venoso braquiocefálico derecho levemente disminuido de calibre. Vena cava superior de calibre conservado y permeable, sin evidencias de trombos. Venas axilares permeables. Corazón de tamaño normal. Aumento de calibre de la arteria pulmonar, mide 34 mm. No se observan adenopatías hiliares o mediastínicas. Ganglios mediastínicos e hiliares derechos calcificados. Tráquea y bronquios permeables. No se observan focos de condensación. Granuloma calcificado en el lóbulo superior derecho. No se observa derrame pleural.

Impresión:
Trombosis venosa crónica y estenosis de vena yugular interna derecha con flujo marginal. Leve disminución de calibre del tronco venoso braquiocefálico derecho. Aumento de calibre de la arteria pulmonar.